Descripción de hallazgos: Árbol traqueo-bronquial principal permeable. No se observa imágenes de condensación. Atelectasia subsegmentaria basal anteromedial izquierda. Nódulo sólido subpleural de 5 mm en el segmento basal lateral izquierdo (imagen 91) y otro de 4 mm en el segmento apical del LSD (imagen 26). Derrame pleural laminar izquierdo. Superficie pericárdica sin alteraciones. Corazón de tamaño normal. Grandes vasos mediastínicos de trayecto y calibre normales. No se observan linfonodos mediastínicos aumentados de tamaño. No se observa adenopatías axilares. Cambios quirúrgicos en mama izquierda. Compromiso osteolítico del cuerpo vertebral L1, con colapso del cuerpo vertebral y retropulsión del muro posterior, comprimiendo el canal raquídeo.
Impresión diagnóstica: Nódulos pulmonares bilaterales, de naturaleza indeterminada. Derrame pleural laminar izquierdo. Fractura en hueso patológico del cuerpo vertebral L1, con compresión del canal raquídeo.